DESCRIPCIÓN DE HALLAZGOS: Se logra contraste suficiente para diagnóstico a nivel de arteria pulmonar y ramas segmentarias. principales. No se observan defectos de llene sugerentes de trombos. Arteria pulmonar a nivel de la bifurcación de calibre normal. Cámaras cardiacas de tamaño normal, sin desviación de septo y con relación VD/VI menor a 1. Grandes vasos mediastínicos de trayecto y calibre normal. Leve cantidad de líquido pericárdico. Tubo de traqueostomía con extremo distal a 48 mm de la carina. Engrosamiento difuso de las paredes de la tráquea y los bronquios principales, con estenosis de su lumen mayor a con escaso lumen permeble en esta adquisión con menor inspiración. Signos de atrapamiento aéreo a izquierda y basal derecho. No se observan imágenes de condensación en el parénquima pulmonar. Pequeño focos de vidrio esmerilado peribronquiales y centrolobulillares en lóbulo medio y en segmentos basales de ambos lóbulos inferiores, de aspecto inflamatorio. Nódulo cavitado, de 4 mm basal lateral derecho sin cambios. El nódulo medial del lóbulo medio disminuyo de tamaño, mide 3 mm y tiene morfología poligonal, con aspecto de linfonodo intrapulmonar. Broncoceles calcificados en el lóbulo inferior izquierdo sin cambios. No se observa derrame pleural. No se observa linfonodos mediastínicos aumentados de tamaño.
IMPRESIÓN: Examen sin evidencias de tromboembolismo pulmonar. Signos de policondritis con persistencia de engrosamiento parietal traqueobronquial difuso, y estenosis del lumen. Nódulos pulmonares de aspecto benigno. Las opacidades basales y de lóbulo medio son sugerentes de proceso inflamatorio-infeccioso. Broncoceles calcificados del lóbulo inferior izquierdo.